Descripción de hallazgos:
Tráquea y bronquios de calibre normal, permeables. Secreciones traqueales. Tubo de traqueostomía a 64 mm de la carina. Derrame pleural bilateral moderado, con densidad de agua, sin signos de organización. Atelectasia del lóbulo inferior derecho, lóbulo medio y parte del lóbulo inferior izquierdo. Ascenso del hemidiafragma derecho. No se identifica áreas de condensación. Corazón de tamaño normal. Calcificaciones en arterias coronarias y en el anillo valvular mitral. Escaso derrame pericárdico. Arteria pulmonar de calibre normal. Aorta de calibre normal, con placas de ateroma calcificadas en el cayado. Catéter yugular derecho y epicutáneo izquierdo con extremo distal en vena cava superior. No se han agregado adenopatías mediastino. Sonda enteral avanzada a estómago. No se identifica lesiones óseas destructivas. Fracturas antiguas costales derechas. Secuelas de espondilodiscitis T8-T9. Osteopenia difusa y algunos signos de osteodistrofia renal. Calcificaciones puntiformes en el plano cutáneo de la pared torácica anterior.

Impresión:
Moderado derrame pleural bilateral. Y atelectasia de lóbulo medio, lóbulo inferior derecho y parcial del lóbulo inferior izquierdo. Secuelas de espondilodiscitis T8-T9. Ateromatosis aortocoronaria.